Tomografía computada de tórax

Hallazgos:
Árbol traqueo-bronquial principal permeable. No se observan imágenes de condensación. Atelectasias subsegmentarias bibasales. Densidades lineales y opacidades en banda periféricas de los lóbulos inferiores, asociadas a escasas bronquiolectasias por tracción. No se observaba panal. No se identiican nódulos mayores a 4 mm. Superficies pleurales y pericardio sin alteraciones. No hay derrame. Corazón de tamaño normal. Cambios quirúrgicos de reemplazo valvular aórtico - raíz aórtica. Grandes vasos mediastínicos de trayecto normales. Dilatación de la aorta ascendente, mide 41 mm de eje mayor. El tronco d ela arteria pulmonar mide 26 mm. No se observan linfonodos mediastínicos aumentados de tamaño. Esqueleto torácico con cambios degenerativos. Pequeño nódulo hipodenso tiroideo izquierdo. Pequeñas hernias diafragmáticas posteriores con contenido adiposo.

Impresión:
Los hallazgos descritos en el parénquima pulmonar pueden corresponder a cambios fibróticos iniciales. Dilatación de la aorta ascendente y signos de reemplazo valvular aórtico - raíz aórtica.